Informe de TC de tórax
Hallazgos: Tráquea y bronquios permeables. Pequeñas bronquiectasias en ambos lóbulos inferiores y leve engrosamiento de las paredes bronquiales bilaterales. No se observan focos de condensación. Persiste el patrón micronodular en lóbulo superior derecho asociado a engrosamiento de los septos similar a estudio previo. Moderado derrame pleural derecho asociado a engrosamientos pleurales nodulares a derecha de hasta 15 mm, que realzan con el uso de contraste. No se observa derrame pleural izquierdo. Cambios postquirúrgicos en región apical del lóbulo superior derecho. Atelectasias subsegmentarias bibasales, en língula, lóbulo medio y de los segmentos basales posterior y medial del lóbulo inferior derecho. Algunas imágenes de impactación mucosa bronquial bilateral, mayores en lóbulo superior derecho y língula. Tenues áreas de vidrio esmerilado pulmonar peribroncovascular adyacentes al derrame pleural y en base izquierda. Corazón de tamaño normal. Calcificación en anillo valvular mitral y algunas en vasos coronarios. Tronco de la arteria pulmonar de 29 mm. Aorta de calibre normal, elongada, con placas de ateroma calcificado en las paredes. Gran adenopatía subcarinal de 29 mm con centro hipodenso, posiblemente necrótico. Adenopatías prevascular de 15 mm, paratraqueal derecha de 12 mm. Adenopatía paraaórtica izquierda de 12 mm y pequeñas retrocrurales de hasta 5 mm. Algunos linfonodos paratraqueales calcificados. Adenopatías axilares derechas de morfología redondeada, con una de mayor tamaño de 23 mm. En relación plano muscular superficial e intercostal de la pared torácica derecha, aproximadamente a nivel del 9ª y 10º espacio intercostal, se identifica la presencia de lesiones nodulares que presentan realce con el contraste e impresionan infiltrar los planos musculares, estos miden hasta 19 mm de espesor. Se asocia además signos de esclerosis e irregularidad de la cortical ósea del 10º arco costal derecho adyacente. Existen además otra lesión engrosamiento nodular de 16 mm entre el tercer y cuarto arco costal anterior derecho, a nivel de la unión esternocostal. Cambios degenerativos en columna y aumento la cifosis dorsal. Catéter de quimioterapia subclavio derecho con extremo distal en vena cava superior.
Impresión: Engrosamiento pleurales nodulares derechos, posiblemente secundarios. Moderado derrame pleural ipsilateral. Adenopatías mediastínicas, pequeñas retrocrurales, axilares derechas y lesiones nodulares en la pared torácica derecha, así como la lesión esclerótica del 10º arco costal derecho, impresionan de aspecto secundario. Patrón micronodular en el lóbulo superior derecho, sin cambios significativos. Los hallazgos descritos pueden estar en contexto de recaída de un síndrome linfoproliferativo. Lesiones de estirpe sarcomatosas la pared torácica derecha parecen menos probables.